HALLAZGOS: Vía aérea central permeable. Parénquima pulmonar poco insuflado, sin imágenes de condensación. No observo masas o nódulos pulmonares sospechosos. Corazón y vasos mediastino de calibre y trayecto normales. Calcificación leve de la aorta y las coronarias. No hay alteración de la pleura, ni el pericardio.
IMPRESIÓN: Leve calcificación aortocoronaria.